TC de tórax

Hallazgos:
Vía aérea central permeable. Tenues opacidades en vidrio esmerilado lóbulos superiores, asociado a trazas de enfisema. Opacidad nodular basal medial del lóbulo inferior derecho de 7 mm (imagen 212). Corazón y vasos mediastino de calibre normal, no observo adenopatías hiliares ni mediastínicas. Reservorio subcutáneo pared torácica superior derecha, extremo del catéter proyectado en cava superior. Superficie de la pleura, pericardio sin alteración. No observo lesión ósea destructiva.

Impresión diagnóstica:
Bronquiolitis respiratoria asociada a leve enfisema, en espectro de enfermedades asociadas al hábito tabáquico. Opacidad nodular en lóbulo inferior derecho, se sugiere controlar con tomografía en seis meses.